Hallazgos: Vía aérea principal permeable. No se identifican focos de condensación ni nódulos sospechosos. Atelectasia subsegmentaria bibasales, mayor la izquierda. Cisura accesoria en el lóbulo superior izquierdo. Derrame pleural leve a izquierda con componente intracisural, no presente en examen previo. No se identifica linfonodos hiliares ni mediastínicos mayores de 10 mm. Linfonodo calcificado en región axilar izquierda. Aorta torácica de trayecto y calibre normales. Severa dilatación de arterias bronquiales. Tronco de arteria pulmonar de 28 mm. Persisten algunas imágenes de trombos en la circulación arterial pulmonar, ya descritas en estudios previos. Corazón de tamaño normal. Esqueleto torácico sin lesiones óseas traumáticas ni destructivas..
Impresión: Leve derrame pleural izquierdo. Resto sin variaciones significativas.